Hallazgos: Aorta torácica de calibre conservado en todos sus segmentos. Tronco de la arteria pulmonar de 24 mm de diámetro. Corazón de tamaño normal. Linfonodos mediastínicos de tamaño normal. Superficies pleurales y pericardio sin alteraciones. Vía aérea central permeable. No se observan focos de condensación ni nódulos de aspecto sospechoso. Banda atelectásica en el segmento superior del lóbulo inferior derecho. Esqueleto torácico sin lesiones destructivas ni infiltrativas evidentes.
Impresión diagnóstica: Examen sin hallazgos patológicos.